INFORME DE TC DE TÓRAX

HALLAZGOS:
Árbol traqueo-bronquial principal permeable. Pulmones poco insuflados, presentan opacidades basal posterior bilateral que se revierten al adquirir en prono, de aspecto hipoventilatorio. El lóbulo inferior derecho, en la región paravertebral presenta foco de forma irregular de aumento de la densidad, asociado a dilatación de los bronquios locales, que mide unos 15 mm, y probablemente corresponda a fibrosis posicional, sin embargo se sugiere controlar. Nódulo subpleural de 5 mm en lóbulo inferior izquierdo (serie 4 imagen 64). Superficies pleurales y pericardio sin alteraciones. Corazón de tamaño normal. Grandes vasos mediastínicos de trayecto y calibre normales. No se observan linfonodos mediastínicos aumentados de tamaño. Esqueleto torácico sin lesiones traumáticas ni infiltrativas evidentes.

IMPRESIÓN DIAGNÓSTICA:
Opacidad paravertebral del lóbulo inferior derecho, y nódulo del lóbulo inferior izquierdo, de aspecto indeterminado, se sugiere controlar.